Tomografía computada de tórax
Hallazgos: Vía aérea principal y bronquios proximales permeables. Imágenes reticulares sub-pleurales bilaterales mayor a derecha, asociado a bronquielectasias por tracción predominando en lóbulo inferior derecho. Escaso vidrio esmerilado. No se observa panalización como rasgo predominante. Enfisema paraseptal bilateral. No se observan imágenes de condensación. No se observan nódulos sospechosos. No se observa derrame pleural ni neumotórax. Corazón de tamaño normal. Calcificaciones parietales aórticas y coronarias. Adenopatía pre-aórtica de 11 mm. Signos de daño hepático crónico asociado a hipertensión portal, caracterizado por esplenomegalia y circulación colateral, destacando dilatación de estructuras vasculares en el cojinete adiposo epipericárdico y várices paraesofágicas. No se observa ascitis en los cortes axiales superiores del abdomen. Vesícula en porcelana asociado a colelitiasis. Cambios degenerativos de la columna dorso-lumbar, asociado a acuñamiento de la vértebra L1. Secuelas de fracturas costales bilaterales. No se observan otras lesiones óseas destructivas ni traumáticas.
Impresión: Enfisema pulmonar asociado a fibrosis pulmonar. Ateromatosis aórtica y coronaria. Adenopatía pre-aórtica inespecífica.